Tomografía computada de tórax
Hallazgos: Árbol traqueo-bronquial principal permeable. Persiste intersticio axial y periférico engrosado, junto con opacidades en vidrio esmerilado difusas Atelectasias subsegmentarias bilaterales Derrame pleural izquierdo de mayor cuantía respecto a examen previo No se observan nódulos sospechosos Pericardio sin alteraciones. Corazón aumentado de tamaño, con dilatación de sus cuatro cavidades. Dilatación de la aorta ascendente de 42 mm de diámetro. Aumento del calibre del tronco de la arteria pulmonar de 46 mm. Defecto de llene periférico en la arteria interlobar derecha y otros defectos en arterias segmentarias de los lóbulos inferiores Adenopatía paratraqueal interior derecha de 11mm. Nódulo tiroídeo izquierdo hipodenso de 12mm Fracturas antiguas costales izquierda.
Impresión: Persisten signos de edema pulmonar con aumento del derrame pleural izquierdo (leve-moderado) Dilatación del tronco de la arteria pulmonar y signos sugerentes de TEP crónico.